DESCRIPCIÓN DE HALLAZGOS:
Árbol tráqueo-bronquial principal permeable. Pulmones adecuadamente insuflados, sin imágenes de condensación. Nódulo de 4 mm sólido en el segmento apical del lóbulo superior derecho (imagen 111). Otro pequeño nódulo de 3 mm en el segmento basal anterior del lóbulo inferior derecho (imagen 215). Dos pequeños nódulos calcificados a derecha, benignos. La línea pequeño quiste pulmonar en hígado de 6 mm en el segmento basal posterior del lóbulo inferior derecho, inespecífico. Superficies pleurales y pericardio sin alteraciones. Bocio difuso a expensas de masa tiroidea derecha de 46 mm, que se extienden si discretamente mediastino superior y determina leve disminución de calibre y desplazamiento de la tráquea hacia la izquierda. Grandes vasos mediastínicos permeables y de calibre normal, con placas de ateroma parcialmente calcificadas aórticas y en troncos supraaórticos. Corazón de tamaño normal. Calcificaciones en arterias coronarias. No se observa derrame pericárdico. Esqueleto torácico con signos de espondilosis multisegmentaria, sin lesiones traumáticas ni infiltrativas evidentes.

IMPRESIÓN:
Pequeños nódulos pulmonares derechos de naturaleza indeterminada. Bocio, a expensas de masa del lóbulo derecho. Ateromatosis aortocoronaria.